Tomografía computada de tórax

Hallazgos:
Árbol tráqueo-bronquial principal permeable. No se observan imágenes de condensación evidentes. Dos pequeños nódulos pulmonares izquierdos de hasta 4 mm, calcificados. Tenues opacidades nodulares centrolobulillares a nivel del segmento basal posterior del lóbulo inferior derecho. Corazón de tamaño normal. Grandes vasos mediastínicos de trayecto y calibre normales. No se observa linfonodos mediastínicos aumentados de tamaño. Linfonodos axilares calcificados izquierdos, el mayor de 10 mm. No se observa derrame pleural. Esqueleto torácico sin evidencias de lesiones destructivas. Catéter central izquierdo con extremo distal en vena cava superior.

Impresión:
Sin evidencia de diseminación secundaria. Tenues opacidades centrolobulillares en vidrio esmerilado basales derechas, que pueden ser de origen inflamatorio.